Informe de TC de tórax
Hallazgos: Se observa numerosas placas de engrosamiento pleural, algunas calcificadas. En la cúpula frénica izquierda se observa la placa de engrosamiento de mayor tamaño y grosor la que alcanza aproximadamente 1,8 cm. Esto se asocia a bandas parenquimatosas lineales, algunas perpendiculares a la superficie pleural y otras paralelas a ella. En el segmento basal posterior del lóbulo inferior derecho se identifica una opacidad focal periférica de aproximadamente 3,2 cm de diámetro en el eje mayor, hacia la cual se incurvan estructuras broncovasculares. Se asocia a una placa pleural calcificada. En el segmento basal posterior del lóbulo inferior izquierdo se identifica otra opacidad focal periférica de similares características, también asociada a una placa de engrosamiento pleural. Estas lesiones no presentan variaciones significativas con respecto a tomografia computada previa del año 2006 Disminución de volumen de ambos lóbulos superiores, los cuales presentan áreas densas en cuyo espesor se aprecia estructuras bronquiales distorsionadas dilatadas. Esto no estaba presente en el examen previo mencionado. La tráquea se observa desviada hacia la derecha en forma secundaria a la disminución de volumen del lóbulo superior de ese lado. El árbol bronquial se observa permeable. Cámaras cardiacas de tamaño normal.
Impresión: Las imágenes descritas son compatibles con enfermedad pleural relacionada al asbesto y asbestosis. Las opacidades focales descritas en los segmentos basales posteriores de ambos lóbulos inferiores tienen características compatibles con atelectasias redondas. Atelectasia y signos de fibrosis de reciente aparicion en ambos lóbulos superiores.